DESCRIPCIÓN DE HALLAZGOS: Árbol tráqueo-bronquial principal permeable. Grandes vasos mediastínicos de trayecto y calibre normal. Pulmones bien insuflados, imágenes de condensación que afectan los segmentos apical y posterior del LSD y el segmento superior y basal posterior del LID. A la izquierda, se observan focos de condensación subpleurales en los segmentos superior y basal posterior de LII y áreas de infiltrado en vidrio esmerilado en el segmento apicoposterior de LSI, el segmento superior y basal lateral de LII. No se observa derrame pleural. No se observa linfonodos mediastínicos aumentados de tamaño. Corazón de tamaño normal.
IMPRESIÓN: Enfermedad pulmonar multifocal. En el diagnóstico diferencial considerar infección, vasculitis, COP.